Hallazgos: Tos crónica en paciente tabáquico, nódulos pulmonares, se cuenta con examen de 2018. Hallazgos. Tráquea permeable. Engrosamiento difuso de las paredes bronquiales. En este estudio se ha hecho evidente oclusión del bronquio intermedio, que determina atelectasia completa del lóbulo inferior derecho, con broncograma mucoso. El lóbulo medio está ventilado pero presenta opacidades centrolobulillares en vidrio esmerilado y de relleno alveolar de predominio central múltiples y abundante contenido hipodenso endobronquial. El lóbulo medio además muestra menor densidad, con menor en el calibre de las estructuras vasculares, posiblemente por bronquiolitis constrictiva. En región central del lóbulo inferior derecho se observa un área sólida hipovascular parcialmente delimitable de aproximadamente 39 mm, en relación a la oclusión bronquial descrita previamente. Enfisema paraseptal sustancial y centrolobulillar moderado. No se observa derrame pleural. Grandes vasos mediastínicos permeables. Menor calibre de las ramas de la arteria pulmonar para el lóbulo medio y lóbulo inferior derecho. Placas de ateroma parcialmente calcificadas parietales aórticas y en troncos supraaórticos. Leve dilatación de arterias bronquiales derechas, se dirigen fundamentalmente al lóbulo inferior. Corazón de tamaño normal, calcificaciones en arterias coronarias, no se observa derrame pericárdico. Linfonodos mediastínicos paratraqueales inferiores derechos de hasta 13 mm. Nódulo hipodenso tiroideo izquierdo. Sin lesiones óseas de carácter agresivo. Engrosamiento difuso de la glándula suprarrenal izquierda. Linfonodos adyacentes a la curvatura mayor del estómago levemente aumentados de tamaño, parcialmente visibles en este estudio.
Impresión diagnóstica: Atelectasia lobar inferior derecha, con obstrucción completa del bronquio intermedio con posible lesión central. Compromiso centrolobulillar del lóbulo medio, que puede ser de origen inflamatorio. Extenso enfisema pulmonar. Ateromatosis aortocoronaria. Engrosamiento de glándula suprarrenal izquierda. Adenopatías mediastínicas.